Tomografía computada de tórax
Descripción de hallazgos: Árbol tráqueo-bronquial principal permeable. Pulmones adecuadamente insuflados. Atelectasias subsegmentarias del lóbulo medio. Múltiples nódulos pulmonares de límites irregulares distribuidos en ambos campos, los de mayor tamaño miden 16 mm LSI (imagen 34), y 19 mm en LID (imágen 51). Leve derrame pleural laminar mayor a izquierda y leve derrame pericárdico. Corazón de tamaño normal. Dilatación de la aorta ascendente, de calibre de 40 mm. Arteria pulmonar dilatada en 31 mm. Calcificación parietal de la aorta descendente. No se observan linfonodos mediastínicos mayores con aumento de tamaño significativo. Esqueleto torácico evaluable sin lesiones. Cavidad abdominal evaluable sin lesiones. Nódulo suprarrenal derecho de 10 mm con densidad de -1UA.
Impresión: Múltiples nódulos pulmonares sólidos y sub sólidos, que en el contexto clínico impresionan como compromiso pulmonar por vasculitis, parece menos probable etiologia infecciosa. Ectasia de aorta ascendente. Leve aumento de calibre de arteria pulmonar sugerente de hipertensión pulmonar. Adenoma suprarrenal derecho.